Tomografía computada de tórax

Hallazgos:
Se compara con estudio del 21 de noviembre del 2013, de otro centro imaginológico, respecto del cual se constata la estabilidad en el tamaño de la masa pulmonar del segmento basal posterior izquierdo, la que mide 4.3 cm de diámetro mayor, con centro necrótico, realce periférico y que contacta la pleura adyacente. No se observan nódulos satélites ni en el resto del parénquima. No se observan las imágenes en vidrio esmerilado ni en árbol en brote descritas previamente. También se encuentra sin variación el conglomerado de adenopatías hiliares izquierdas, con centro necrótico, que miden en conjunto aproximadamente 39 mm e invaden sin obstruir el bronquio de la língula y del segmento superior del LII y estenosan el segmento proximal de la arteria lobar inferior de ese lado. No se observan otras adenopatías hiliares, mesentéricas ni parietales. Vasos mediastínicos de calibre y trayecto normales. No se observa derrame pleural ni neumotórax. Corazón de tamaño normal, sin derrame pericárdico. Incidentalmente se observa un nódulo suprarrenal derecho que realza progresivamente tras la administración de medio de contraste y que impresiona corresponder a un implante secundario. Hipodensidad cuneiforme renal izquierda, aparentemente isquémica. Estructura ósea torácica sin hallazgos relevantes que consignar.

Impresión:
Masa pulmonar izquierda, con adenopatías hiliares ipsilaterales, sin variaciones respecto a estudio anterior. Nódulo suprarrenal derecho compatible con un implante secundario.